HALLAZGOS:
Tráquea y bronquios principales permeables, secuelas de lobectomía superior derecha. Traqueocele posterolateral derecho. Alteraciones de aspecto cicatricial en la región apical del pulmón derecho, con engrosamiento pleural y aumento de la grasa extrapleural. La imagen nodular del vértice del pulmón derecho de 1.5 mm de diámetro, no presenta variaciones. No se observa derrame pleural. Grandes vasos mediastinicos sin alteración significativa. No se observa adenopatías mediastínicas.

IMPRESIÓN DIAGNÓSTICA:
Control de Ca de páncreas. Nódulo pulmonar derecho sin variaciones.